Tomografía computada de tórax

Hallazgos:
Árbol tráqueo-bronquial principal permeable. Grandes vasos mediastínicos de trayecto y calibre normal. Aorta ascendente mide 32 mm, descendente mide 21 mm y tronco de arteria pulmonar mide 22 mm. Leve ateromatosis cálcica aortica y coronaria. Discreto enfisema y tenues áreas de aumento de la atenuación en vidrio esmerilado en ambos ápices pulmonares. Pulmones bien insuflados, sin imágenes de condensación. Pequeño nódulo calcificado en segmento superior del LII, benigno. No se observa derrame pleural. Adenopatías hiliares bilaterales y mediastínicas en ventana aortopulmonar, paratraqueales inferiores y subcarinales de hasta 19 mm. Se observan adenopatías axilares bilaterales de hasta 15 mm a derecha. Corazón de tamaño normal.

Impresión diagnóstica:
Adenopatías hiliares bilaterales, mediastínicas y axilares bilaterales compatible con proceso linfoproliferativo. Ateromatosis cálcica aortica y coronaria